Informe de TC de tórax

Descripción de hallazgos:
No observo alteraciones significativas del esqueleto torácico ni las partes blandas del tórax. Tráquea y bronquios principales permeables. Pulmones insuflados sin condensación, nódulos, ni masas. No hay derrame pleural, ni pericárdico. Timo de tamaño normal para la edad de la paciente. Corazón y vasos del mediastino de características normales.

Impresión diagnóstica:
Sin hallazgos de significado patológico.